TOMOGRAFÍA COMPUTADA DE TÓRAX
HALLAZGOS: Vía aérea principal permeable. Focos de vidrio esmerilado pequeños, alguno redondeados, peribroncovasculares y predominantemente periféricos, en todos los lóbulos, en las bases se acompañan de imágenes en banda e incipiente focos de condensación periféricos. No se observa derrame pleural. Grandes vasos mediastínicos de calibre normal. Calcificaciones parietales en el arco aórtico. Corazón de tamaño normal, no se observa derrame pericárdico. No se observan adenopatías ni lesiones óseas de carácter agresivo.
IMPRESIÓN: Neumonía multifocal con caracteres altamente sugerentes de Covid 19. Ateromatosis aórtica.